Tomografía computada de tórax
Hallazgos: Árbol traqueobronquial principal permeable. Pulmones adecuadamente insuflados, sin imágenes de condensación ni nódulos. Superficies pleurales y pericardio sin alteraciones. Corazón de tamaño normal. Grandes vasos mediastínicos de trayecto y calibre normales.. No se observa linfonodos mediastínicos aumentados de tamaño. Esqueleto torácico sin lesiones secundarias. Leves cambios degenerativos en columna dorsal.
Impresión: Sin evidencia de diseminación secundaria.